Hallazgos:
Árbol traqueo-bronquial principal permeable. No se observa focos de condensación. Atelectasia subsegmentaria y pequeñas calcificaciones en la língula. En el segmento basal posterior del lóbulo inferior derecho se observa un nódulo sólido de 5 mm (imagen 194). Otro nódulo de 3 mm en el segmento basal lateral del mismo lóbulo (imagen 181). Ambos estaban presentes en cortes de tórax de tomografía de 2015. Leve enfisema pulmonar centroacinar. Superficies pleurales y pericárdica sin alteraciones. Corazón de tamaño normal. Grandes vasos mediastínicos de calibre y trayecto normales. No se observa linfonodos mediastínicos aumentado de tamaño. Esqueleto torácico sin lesiones traumáticas ni infiltrativas evidentes.

Impresión diagnóstica:
Nódulos pulmonares del LID, de naturaleza indeterminada, estables en tamaño. Leve enfisema pulmonar.